TC DE TÓRAX
HALLAZGOS: Árbol traqueo-bronquial principal permeable. No se observa imágenes de condensación ni nódulos sospechosos mayores de 3 mm. Pequeños nódulos sólidos calcificados de 3 mm en lóbulos superiores, benignos. Superficies pleurales y pericardio sin alteraciones. Corazón de tamaño normal. Grandes vasos mediastínicos de calibre y trayecto conservados. No se identifica linfonodos mediastínicos aumentados de tamaño. No se observan lesiones óseas infiltrativas ni destructivas evidentes en el esqueleto torácico. Nódulo tiroideo en el istmo de 6 mm.
IMPRESIÓN DIAGNÓSTICA: Seguimiento de cáncer de colon sin evidencia de diseminación torácica de primario conocido.